Tomografía computada de tórax

Hallazgos:
Extensos focos de condensación que comprometen gran parte del lóbulo inferior, y la región central de lóbulo medio y lóbulo superior derechos, esta lesión rodea completamente la rama interlobar de la arteria pulmonar y determina estenosis significativa de la vena pulmonar inferior derecha. El parénquima pulmonar no comprometido del campo derecho, presenta engrosamiento septal difuso y varias imágenes nodulares pequeñas, compatibles con linfangitis carcinomatosa. Campo pulmonar izquierdo, de evaluación algo limitada por artefacto de movimiento respiratorio, no se observa nódulos ni masas pulmonares. Hay extenso compromiso mediastínico, confluente, en la región hiliar, sub carinal y para traqueal bilateral además de adenopatías pre vasculares y mamaria internas a izquierda. También se observa adenopatías para aórticas bilaterales. Derrame pleural de aspecto loculado a nivel de la cisura mayor derecha. Aorta y arteria pulmonar permeables, aumento del calibre del tronco de la arteria pulmonar hasta 4.1 cm. Vena cava superior permeable. Corazón de tamaño normal, no hay alteraciones pericárdicas. A nivel del agujero de conjunción derecho D12 - L1 se observa una masa con densidad de partes blandas y realce tras la administración de contraste, de aproximadamente 2 cm. Engrosamiento nodular de ambas glándulas supra renales. Adenopatía en torno al tronco celíaco, de 2 cm.

Impresión:
Extensa lesión tumoral broncogénica que compromete el campo pulmonar derecho asociado a signos de linfangitis carcinomatosa, adenopatías mediastínicas confluentes ipsi y contra laterales, adenopatías abdominales. Lesiones de aspecto secundarios en las glándulas supra renales. Lesión descrita en agujero de conjunción D12 - L1, impresiona corresponder a tumor de la vaina neural como primera posibilidad diagnóstica. Signos de hipertensión pulmonar.